INFORME DE TC DE TÓRAX

DESCRIPCIÓN DE HALLAZGOS:
No se observa nódulos pulmonares. Árbol traqueo bronquial principal permeable, con variante anatómica (el bronquio del segmento posterior del lóbulo superior derecho nace en forma independiente desde el bronquio intermedio). No se observa linfonodos mediastínicos aumentados de tamaño. Las estructuras vasculares mediastínicas no presentan alteraciones. Cámaras cardiacas de tamaño normal.